Informe de TC de tórax

Descripción de hallazgos:
Tráquea y bronquios permeables, de calibre conservado. Importante derrame pleural derecho con atelectasia y condensación completa del lóbulo inferior, lóbulo medio y parte del lóbulo superior. El derrame pleural presenta engrosamiento de contorno liso de las hojas pleurales, compatible con exudado. No se observan engrosamientos nodulares. En el espesor de la condensación no hay imágenes nodulares, masas ni regiones hipodensas. Leve a moderado derrame pleural izquierdo también asociado a engrosamiento pleural. Leve atelectasia en el lóbulo inferior izquierdo. Grandes vasos de trayecto y calibre conservado. Corazón de tamaño normal. Pericardio sin alteraciones. Linfonodos hiliares y mediastínicos normales. Catéter de drenaje pleural derecho bien posicionado en la región basal.

Impresión diagnóstica:
Importante derrame pleural derecho y moderado a izquierda. Condensación y atelectasia pulmonar mayor a derecha.